Informe de TC de tórax
Descripción de hallazgos: Tráquea y bronquios principales permeables. Pulmones adecuadamente insuflados, con enfisema leve de predominio centrolobulillar y en lóbulos superiores. Superficies pleurales libres, sin derrame pleural. Corazón y vasos del mediastino de calibre y trayecto conservado. Adenopatías en la región subcarinal, de hasta 18 mm. Lesión mediastínica con calcificación circunferencial en la región para traqueal, de 25 mm. Adenopatías no confluentes y de hasta 20 mm en ambas regiones axilares. No hay derrame pleural ni pericárdico.
Impresión: Adenopatía subcarinal, adenopatías axilares bilaterales. Lesión calcificada, de aspecto residual, en la región paratraqueal del mediastino. Enfisema pulmonar leve.